TOMOGRAFÍA COMPUTADA DE TÓRAX

HALLAZGOS:
Examen técnicamente adecuado, con buena opacificación de la arteria pulmonar en sus ramas. No se observan defectos de llene en el árbol arterial pulmonar compatibles con trombos, con repermeabilización de rama arteriales para el lóbulo medio y segmentarias del lóbulo inferior derecho. Tronco arteria pulmonar de calibre normal, mide hasta 23 mm. Corazón de tamaño normal, sin desviación de septo y con relación VD/VI menor a 1. Ha disminuido la cuantía derrame pericárdico, actualmente con mínima cantidad de líquido. Grandes vasos mediastínicos de trayecto y calibre normal Árbol tráqueo-bronquial principal permeable. Leve engrosamiento bronquial de predominio hacia los lóbulos superiores. Ha aparecido un foco de condensación de morfología poligonal, peribroncovascualar en el segmento apical de lóbulo superior derecho. Ha disminuido de tamaño la imagen nodular en segmento anterior de lóbulo superior izquierdo, actualmente de 15 x 10 mm. Múltiples nódulos sólidos difusos en ambos campos pulmonares, de distribución aleatoria, de hasta 18 mm, con algunos de ellos cavitados. Atelectasia subsegmentaria bibasales y língula. No se identifica derrame pleural. No se identifican linfonodos mediastínicos mayores 10 mm. No se observan lesiones óseas traumáticas ni destructivas.

IMPRESIÓN:
Examen sin evidencia de tromboembolismo pulmonar. Foco de condensación poligonal en lóbulo superior derecho, indeterminado. Puede ser de origen inflamatorio-infeccioso. Controlar. Múltiples nódulos pulmonares bilaterales, algunos de ellos cavitados, de aspecto metastásico.